TC DE TÓRAX

HALLAZGOS:
Árbol tráqueo-bronquial principal permeable. Densidades reticulares intralobulillares de predominio subpleural y en lóbulos inferiores, asociada a escasas bronquielectasias por traccion. Hay áreas de aumento de la densidad en vidrio esmerilado presentes en examen previo que ya no son visibles, y otros focos que han aparecido, especialmente en LID. No se observa panalizacion. Enfisema paraseptal basal izquierdo sin cambios Nódulo en segmento apicoposterior del LSI de 6 mm, y de 4 mm basal posterior del LII, sin cambios. Tronco de la arteria pulmonar de calibre aumentado, mide 35 mm, sin cambios respecto a examen previo. No se observa derrame pleural. No se observa linfonodos mediastínicos aumentados de tamaño. Corazón aumentado de de tamaño. Calcificaciones parietales aorticas y de arterias coronarias

IMPRESIÓN:
Enfermedad pulmonar difusa, con migración de áreas de vidrio esmerilado, sin evidencia de progresión de fibrosis. Nódulo pulmonar estable. Ateromatosis aortica y coronaria. Aumento del calibre de la arteria pulmonar, sugerente de hipertensión pulmonar. Cardiomegalia.